Hallazgos:
Examen técnicamente adecuado, con buena opacificación de la arteria pulmonar y sus ramas principales. No se observan defectos de llene en el árbol arterial pulmonar compatibles con trombos. Tronco de la arteria pulmonar de 23 mm de diámetro. Cámaras cardiacas de tamaño conservado, con relación VD/VI < 1. Grandes vasos mediastínicos sin alteraciones. Aorta con placas ateromatosas calcificadas en cayado. Pequeñas placas calcificadas en troncos vasculares supraaórticos. No se observan linfonodos mediastínicos mayores de 10 mm. Árbol traqueo-bronquial principal permeable. Foco de condensación y áreas de vidrio esmerilado de predominio central peribroncovascular que comprometen los segmentos anterior y apicoposterior del lóbulo superior izquierdo. Algunas bandas atelectásicas subsegmentarias en bases pulmonares. Leve derrame pleural izquierdo y mínimo pericárdico. No se observan lesiones óseas destructivas evidentes en esqueleto torácico. Hemangiomas en cuerpos vertebrales dorsales.

Impresión:
Examen sin evidencias de tromboembolismo pulmonar. Foco de condensación en el lóbulo superior izquierdo de carácter infeccioso-inflamatorio. Leve derrame pleural izquierdo y mínimo pericárdico Leve ateromatosis aórtica y de troncos vasculares supraaórticos.